Tomografía computada de tórax
Hallazgos: Examen técnicamente limitado por condiciones de la paciente, con opacificación insuficiente de la arteria pulmonar y sus ramas. En estas condiciones no se observan defectos de llene en el árbol arterial pulmonar compatibles con trombos. Tronco de la arteria pulmonar de 35 mm de diámetro. Cámaras cardiacas aumentadas de tamaño en forma global , con relación VD/VI < 1. Grandes vasos mediastínicos de trayecto y calibre conservados, con ateromatosis cálcica aorto-coronaria y de de vasos supraaórticos. Se observan algunos linfonodos mediastínicos aumentados de tamaño, de hasta 24mm a nivel para traqueal inferior derecho. Leve derrame pleural derecho. Árbol traqueo-bronquial principal permeable. Pulmones adecuadamente insuflados, con múltiples focos de densidad en vidrio esmerilado de distribución parcheada, que predominan hacia los segmentos basales y posteriores, asociado a engrosamientos septales bilaterales de predominio basal. Esqueleto torácico sin lesiones de aspecto agresivo.
Impresión: Examen sin evidencias de tromboembolismo pulmonar. Signos tomográficos de edema pulmonar. Cardiomegalia Ateromatosis aorto-coronaria.